Tomografía computada de tórax

Hallazgos:
Vía aérea principal permeable. Secreciones en el lumen de la tráquea distal y bronquio fuente izquierdo, no obstructivas. Engrosamiento parietal bronquial difuso. Masa pulmonar sólida que compromete los segmentos apical y posterior del lóbulo superior derecho, mide aproximadamente 64 x 53 x 48 mm, muestran realce heterogéneo con centro hipodenso, contacta la pleura visceral de la cisura mayor, retrae el parénquima adyacente parénquima adyacente y se extiende al hilio, determinando amputación de las estructuras broncovasculares. Enfisema pulmonar paraseptal leve y centrolobulillar moderado. Numerosos nódulos pulmonares bilaterales sólidos de distribución aleatoria, de distintos tamaños, con centro hipodenso, que varían entre un par de milímetros y 2 cm, con cierto predominio en las bases. Focos de vidrio esmerilado peribroncovasculares en el lóbulo inferior izquierdo y, de menor tamaño, en lóbulo superior izquierdo y lóbulo inferior derecho. No se observa derrame pleural ni neumotórax. Grandes vasos mediastínicos permeables y de calibre conservado. Corazón de tamaño normal, no se observa derrame pericárdico. Calcificaciones parietales aórticas, el origen de los troncos supraaórticos en arterias coronarias. Aumento difuso de tamaño de la glándula tiroides. Linfonodos supraclaviculares, paratraqueales superiores e inferiores derechos, subcarinales, paracardíaco derecho e hiliares bilaterales aumentados de tamaño, con centro hipodenso y realce periférico, los de mayor tamaño en un conglomerado subcarinal de aproximadamente 41 x 26 mm. Lesiones osteolíticas del cuerpo posterior y pedículo izquierdo de T9 y del quinto arco costal derecho, esta última con componente de partes blandas; otras imágenes hipodensas más tenues en cuerpos vertebrales, costillas y apófisis transversas dorsales, inespecíficas.

Impresión:
Masa pulmonar del lóbulo superior derecho, de aspecto neoplásico, con extensión hiliar. Nódulos pulmonares bilaterales, adenopatías mediastínicas, hiliares y supraclaviculares y lesiones osteolíticas vertebrales y costales, de aspecto secundario. Focos de vidrio esmerilado bilaterales, que puede ser de origen inflamatorio o hemorrágico. Enfisema pulmonar. Ateromatosis aortocoronaria. Bocio difuso.